INFORME DE TC DE TÓRAX
DESCRIPCIÓN DE HALLAZGOS: Árbol tráqueo-bronquial principal permeable. Múltiples opacidades de relleno alveolar en vidrio esmerilado, que predominan en las regiones medias e inferiores de ambos pulmones, que se distribuyen en las regiones peribroncovasculares y hacia la periferia. No se observa derrame pleural ni neumotórax. Grandes vasos mediastínicos de trayecto y calibre normales. Corazón de tamaño normal. No se observa linfonodos mediastínicos mayores de 10 mm. Calcificaciones de 2 mm en seno renal derecho.
IMPRESIÓN: Opacidades pulmonares bilaterales con franco predominio de vidrio esmerilado que plantea el diagnóstico diferencial de neumonia viral-atípica y/o neumonia organizada.